TC DE TÓRAX
DESCRIPCIÓN DE HALLAZGOS: Árbol traqueo-bronquial principal permeable, con marcado engrosamiento difuso de las paredes bronquiales. En todos los segmentos pulmonares, predominando del lóbulo medio, se identifican múltiples formaciones nodulares peribroncovasculares y en menor medida periféricas, algunas de ellas confluentes, asociadas a opacidades mal definidas en vidrio esmerilado y engrosamiento septal liso bilateral. La opacidad nodular de mayor tamaño mide hasta 12 mm y se localiza en segmento basal posterior del lóbulo inferior derecho (imagen 268). Otra de similar tamaño pericisurales en el segmento lateral del lóbulo medio. Superficies pleurales y pericardio sin alteraciones. No hay signos de derrame. Corazón de tamaño normal. Grandes vasos mediastínicos de trayecto y calibre normales. Adenopatías mediastínicas paracardíacas derechas e izquierda, en ventana aortopulmonar e hiliares pulmonares bilaterales, la mayor de ellas perihiliar derecha de hasta 14 mm. Otra adenopatía paracardíaca derecha de 14 mm. Esqueleto torácico sin lesiones infiltrativas evidentes. Fracturas antiguas de arcos costales anteriores de la tercera a la sexta costillas derechas, y de la quinta y sexta costillas izquierdas.
IMPRESIÓN DIAGNÓSTICA: Engrosamiento difuso de las paredes bronquiales, asociado a opacidades nodulares y en vidrio esmerilado pulmonares bilaterales, con engrosamiento septal liso bilateral, que pueden estar en contexto compromiso inflamatorio - infeccioso. Consignar infección por germen oportunista. Adenopatías mediastínicas e hiliares pulmonares. Fracturas costales anteriores derechas e izquierdas.